TC de tórax

Hallazgos:
Tráquea y bronquios principales permeables. No se observa imágenes de condensación. Atelectasias subsegmentarias bilaterales de predominio basal. No se observa nódulos pulmonares sospechosos. Nódulos pulmonares calcificados de 2 y 5 mm (imagen 91 y 56), benignos. Ascenso diafragmático posterior izquierdo. Engrosamiento apical pleural bilateral y en segmento apical del lóbulo superior derecho que retrae la pleura y presenta algunas calcificaciones, de aspecto cicatricial. No se observa derrame pleural. Corazón aumentado de tamaño, a expensas de la aurícula izquierda, con relación VD / VI < 1. Pericardio sin alteraciones. Ateromatosis calcificada de arteria coronaria descendente anterior izquierda u aórtica. Defecto de llene en rama de la arteria pulmonar segmentaria posterior del lóbulo superior derecho, compatible con trombo, en este estudio no angiográfico. No se observan otros defectos de llene en ramas de la arteria pulmonar. Grandes vasos mediastínicos de trayecto y calibre normal. No se observa linfonodos mediastínicos mayores de 10 mm. Linfonodos calcificados en grupos hiliar derecho, subaórtico y paratraqueal derecho. No se observa lesiones óseas traumáticas ni destructivas.

Impresión:
Tromboembolismo pulmonar agudo en rama segmentaria del LSD, sin signos de sobrecarga del ventrículo derecho. Examen sin evidencia de metástasis de primario conocido. Ateromatosis coronaria y aórtica. Cambios cicatriciales del lóbulo superior derecho.